TC DE TÓRAX

HALLAZGOS:
Árbol traqueo-bronquial principal permeable. Lobectomía inferior izquierda. Nódulos de hasta 3 mm en el segmento anterior del LSD y en el segmento anterior del LSI, sin cambios (imagen 81 y 88, respectivamente). Nódulo calcificado en el segmento superior del LID de 3 mm, sin cambios (imagen 178). No han aparecido nuevos nódulos. Superficies pleurales y pericardio sin alteraciones. Corazón de tamaño normal. Grandes vasos mediastínicos de calibre y trayecto sin alteraciones. No se observan linfonodos mediastínicos mayores de 10 mm. Esqueleto torácico sin lesiones traumáticas ni infiltrativas. Tiroides heterogénea sin cambios.

IMPRESIÓN:
Nódulos pulmonares bilaterales, estables, sin cambios. Cambios post quirúrgicos de lobectomía izquierda.